TOMOGRAFÍA COMPUTADA DE TÓRAX
DESCRIPCIÓN DE HALLAZGOS: Tráquea y bronquios permeables. En ambos pulmones se observan opacidades lineales periféricas, leve aumento de densidad en vidrio esmerilado, engrosamiento septal, pequeños nódulos menores de 3 mm y nódulos bilaterales de mayor tamaño de predominio peribroncovascular, el de mayor tamaño de 11 mm ubicado en el segmento lateral del LID. Disminución de la densidad en forma difusa en el lóbulo medio. Superficies pleurales normales. Grandes vasos de configuración normal. La aorta ascendente mide 41 mm y la aorta descendente 32 mm. La arteria pulmonar principal mide 25 mm. Corazón de tamaño normal. Calcificaciones parietales aórticas y en arterias coronarias. Pericardio normal. Linfonodo mediastínico paratraqueal levemente aumentado de tamaño, mide 11 mm. Hernia hiatal por deslizamiento.
IMPRESIÓN DIAGNÓSTICA: Las alteraciones visualizadas en el parénquima plantean el diagnóstico de enfermedad metastásica. Dilatación leve de aorta ascendente. Aterosclerosis aortica y coronaria. Hernia hiatal.